TC de tórax
Descripción de hallazgos: Árbol traqueo-bronquial principal permeable. Opacidades parcheadas en vidrio esmerilado de distribución predominantemente periférica, mayores a izquierda, en el lóbulo inferior derecho son de morfología nodular, se acompañan de pequeños focos condensantes e imágenes en banda también periféricos en segmentos basales posterior y lateral del lóbulo inferior izquierdo. Nódulo calcificado de 3 mm en segmento medial del lóbulo medio, benigno. Derrame pleural laminar bilateral. Corazón de tamaño normal. No se observa derrame pericárdico. Grandes vasos mediastinicos de trayecto y calibre normales. Tronco de la arteria pulmonar mide 28 mm. No se observan linfonodos mediastínicos aumentados de tamaño. No se observa lesiones óseas destructivas. Costilla cervical bilateral, como variante anatómica. Disminución de la densidad hepática en forma difusa.
Impresión: Hallazgos altamente sugerentes de neumonía por COVID-19. Esteatosis hepática.